DESCRIPCIÓN DE HALLAZGOS: Vía aérea central permeable. No se identifican imágenes de condensación. No se observan nódulos pulmonares sospechosos mayores de 3 mm. Grandes vasos mediastínicos de calibre y trayecto conservados. Como variante la carótida común izquierda nace el tronco arterioso braquiocefálico. Superficies pleurales y pericardio sin alteraciones. Corazón de tamaño normal. Calcificaciones en vasos coronarios. Adenopatía hiliar derecha de hasta 11 mm. No se identifican otros linfonodos mediastínicos aumentados de tamaño. Lesiones escleróticas en cuerpo vertebral de T12, con una de ellas que presenta compromiso de los elementos posteriores y destrucción de la cortical ósea. Lesión hepática heterogénea que ocupa gran parte del lóbulo izquierdo, acorde con antecedente de neoplasia.
IMPRESIÓN DIAGNÓSTICA: Lesiones escleróticas en cuerpo vertebral de T12 de aspecto agresivo, sugerentes de metástasis. Adenopatía hiliar derecha, indeterminada. Ateromatosis de vasos coronarios.